Informe de TC de tórax
Descripción de hallazgos: La aorta torácica es de calibre normal, marcadamente tortuosa, presentando placas ateromatosas calcificadas a nivel del anillo valvular, arco y aorta descendente, de pequeño tamaño. Calcificación extensa de las arterias coronarias, predominando en tronco y arteria descendente anterior. Corazón de tamaño normal. No hay alteraciones en el pericardio. Arteria pulmonar de calibre normal. En el parénquima pulmonar se observan algunas bronquiectasias cilíndricas pequeñas en el lóbulo y língula, asociadas a imágenes de impactación mucosa distal en “árbol en brote a nivel lingular”. No observo masas pulmonares. No observo adenopatías mediastínicas. Hay leve enfisema de distribución paraseptal en lóbulos superiores.
Impresión: Ateromatosis calcificada de carácter leve predominando en arco y aorta descendente. Marcada tortuosidad de la aorta torácica. Ateromatosis calcificada coronaria extensa. Bronquiectasias en lóbulo medio y língula, con impactación mucosa distal.